Hallazgos:
Tráquea y bronquios principales permeables. Pulmones sin imágenes de condensación ni nódulos sospechosos. No se observa derrame pleural. Grandes vasos mediastínicos de trayecto y calibre normal. Corazón de tamaño conservado. Pericardio sin lesiones. No se observan linfonodos mediastínicos aumentados de tamaño. Nódulo hipodenso de 12 mm en el lóbulo tiroideo derecho. Esqueleto torácico sin lesiones traumáticas ni destructivas.

Impresión diagnóstica:
Nódulo tiroideo derecho.